Hallazgos:
Tráquea y bronquios centrales permeables. No observo áreas de condensación, compromiso intersticial ni derrame pleural. La aorta y la arteria pulmonar son de calibre normal. Corazón de tamaño conservado, derrame pericárdico laminar. En el mediastino llama la atención adenopatías paratraqueales superiores e inferiores derechas y subcarinal. No observo adenopatías axilares ni supraclaviculares.

Impresión:
Adenopatías mediastínicas.